Descripción de hallazgos:
Árbol tráqueo bronquial principal permeable. Patrón micronodular difuso de distribución al azar, sin cambios significativos, junto a leve retículo intralobulillar y vidrio esmerilado periférico bilateral asociado a algunas bronquiolectasias por tracción. No se observa panal. Nódulo de bordes espiculados en segmento superior del lóbulo inferior izquierdo mide 18 mm, sin cambios significativos (medía 17 mm). Aumento de tamaño de nódulos adyacentes a la lesión de mayor tamaño (imágenes 149 y 160), miden 9 y 8 mm (antes 5 y 4 mm); y nuevo nódulo de 7 mm (imágen 157). No se observa derrame pleural ni neumotórax. No se identifica linfonodos mediastínicos aumentados de tamaño. Grandes vasos de calibre y trayecto conservado. Placas de ateroma calcificadas en arco aórtico y aorta descendente. No se observa derrame pericárdico. Corazón de tamaño normal. Calcificaciones coronarias. Hernia hiatal por deslizamiento, con fondo gástrico descendido del tórax. Múltiples lesiones osteolíticas y osteoblástica en columna y parrilla costal, con secuelas de fracturas costales, sin cambios significativos.

Impresión:
Nódulo pulmonar en lóbulo inferior izquierdo descrito previamente, sin cambios respecto a estudio previo. Aumento de tamaño de los nódulos satélite a la lesión principal y aparición de un tercer nódulo en el lóbulo inferior izquierdo. Patrón micronodular bilateral y enfermedad pulmonar difusa con fibrosis, sin variaciones significativas. Metástasis óseas sin cambios. Hernia hiatal. Ateromatosis aórtica y coronaria.